Tomografía computada de tórax
Hallazgos: Aorta torácica de calibre normal, con finas placas calcificadas marginales en la unión sinotubular y aorta descendente y placas calcificadas en el arco inferior. Tronco de arteria pulmonar mide 27 mm. Cámaras cardíacas de tamaño conservado. Extensas calcificaciones coronarias. No se observan linfonodos mediastínicos aumentados de tamaño. No se identifica derrame pleural ni pericárdico. Árbol traqueo bronquial principal permeable. Parénquima pulmonar sin alteraciones significativas.
Impresión: Ateromatosis cálcica aortocoronaria.